Hallazgos: Se observa bilateralmente contenido hipodenso en el lumen de ramas del segmento posterior del inferior derecho, del lóbulo medio y apical del superior derecho asi como en la descendente izquierda, la lingula y anterior del superior izquierdo Condensación atelectasica en la base derecha asociado a derecha pleural de moderada cuantía. Atelectasia basal izquierda con derrame pleural leve. Corazon de tamaño normal sin derrame pericardico.
Impresión diagnóstica: Hallazgos compatibles con TEP bilateral en los segmentos mencionados.